TC DE TÓRAX
HALLAZGOS: Aorta de calibre y trayecto conservado. En particular no se observan imágenes sugerentes de hematoma intramural, disección ni alteración de la integridad de la pared de la aorta. Vasos supraaórticos de trayecto y calibre conservado. La carótida común izquierda se origina el tronco braquiocefálico (variante anatómica). Tronco de la arteria pulmonar mide 20 mm de diámetro. Corazón de tamaño normal. Pericardio sin alteraciones. No se observan linfonodos hiliares ni mediastínicos aumentado de tamaño. No se aprecia derrame pleural ni neumotórax. Tráquea y bronquios principales permeables. Pulmones bien expandidos, sin imágenes de condensación ni nódulos mayores de 5 mm. Esqueleto torácico sin lesiones traumáticas ni destructivas evidentes.
IMPRESIÓN: Examen sin hallazgos de significado patológico.